Tomografía computada de tórax
Descripción de hallazgos: Examen limitado por movimiento de la paciente. Se logra parcial opacificación de la arteria pulmonar, la que se observa de calibre normal a nivel de su tronco principal. Pequeño defecto de llene a nivel de la rama antero medial basal del lóbulo inferior izquierdo. Masa con extensas áreas de necrosis que ocupa el área supraclavicular derecho, totalmente el mediastino antero superior y se extiende hacia el hilio pulmonar derecho, es prevascular, rodea las estructuras bronquiales con signos de infiltración de la vena cava superior, la que se observa con signos de trombosis. Signos de trombosis tumoral de la arteria interlobar y las venas pulmonares superior e inferior derechas. El árbol traqueo bronquial principal se observa permeable, aunque con estenosis relativa del bronquio interlobar derecho por compresión o infiltración por la masa antes descrita. Pulmones hipo insuflados con enfisema centrolobulillar severo. Opacidades parenquimatosas periféricas nodulares a derecha, en el segmento superior del lóbulo inferior, apical del lóbulo superior y posterior del lóbulo superior, que pueden corresponder a la lesión primaria. No hay evidencias de derrame pleural. Leve derrame pericárdico.
Impresión: Control de neoplasia de células pequeñas diseminada con extenso compromiso mediastínico, hiliar y supraclavicular derecho. Hay tres lesiones parenquimatosas pulmonares sólidas a derecha, que pueden corresponder a la lesión primaria. Enfisema pulmonar severo Trombosis tumoral de la arteria interlobar y de las venas pulmonares derechas. Tromboembolismo pulmonar de la rama para el segmento antero medial basal del lóbulo inferior izquierdo.